Descripción de hallazgos:
Traquea y bronquios principales permeables. Pulmones adecuadamente insuflados. No se observan imágenes de condensación y nódulos mayores a 3 mm. Opacidad en banda biapicales, de aspecto residual. Superficies pleurales con discreto engrosamiento laminar bibasal, mayor a derecha, sin derrame. Se observan algunas bandas atelectásicas bibasales. Grandes vasos mediastínicos de trayecto y calibre conservado. Corazón de tamaño normal. Pericardio sin alteraciones. No se observan linfonodos mediastínicos mayores a 10 mm. Linfonodo mediastínico superior levemente aumentado de tamaño, mide 10 mm. Engrosamiento parietal polipoídeo gástrico a nivel del cardias y cuerpo.

Impresión:
Linfonodo mediastínico superior levemente aumentado de tamaño. Bandas atelectásicas bibasales.